TC de tórax
Hallazgos: Árbol traqueo-bronquial principal permeable. Pulmones adecuadamente insuflados, sin imágenes de condensación ni nódulos. Opacidad en vidrio esmerilado y reticular subpleural, asociado bronquiectasias por tracción y panalización, con gradiente apico-basal. Superficies pleurales sin alteraciones. Corazón de tamaño normal. Pericardio sin alteraciones. Calcificaciones parietales aorticas y coronarias. Grandes vasos mediastínicos de trayecto y calibre normales. No se observan linfonodos mediastínicos aumentados de tamaño. Esqueleto torácico sin lesiones.
Impresión diagnóstica: Enfermedad pulmonar intersticial con patrón UIP Ateromatosis calcica aortica y coronaria.